TOMOGRAFÍA COMPUTADA DE TÓRAX
DESCRIPCIÓN DE HALLAZGOS: Tráquea y bronquios principales permeables. Leve dilatación bronquial en los lóbulos inferiores. Tronco de la arteria pulmonar mide 31 mm. Restantes grandes vasos mediastínicos de trayecto y calibre normal. Placas ateromatosas calcificadas en la aorta y en las arterias coronarias. No son visibles imágenes de condensación. Nódulo pulmonar sólido bien delimitado de 16 mm ubicado en el segmento basal anterior del lóbulo inferior derecho (imagen 160), de baja densidad (17 UH), sin calcificaciones, que no ha variado de tamaño respecto a estudio previo. En el estudio anterior, este nódulo realza de forma homogénea tras la administración de medio de contraste. Nódulos calcificados benignos derechos. Nódulos sólidos en el lóbulo inferior derecho de 4 mm en el segmento basal anterior (imagen 141), de 3 y 2 mm en el segmento basal posterior (imagen 144 y 184). Superficies pleurales sin alteraciones. No se observa derrame pleural. No se observa linfonodos mediastínicos aumentados de tamaño. Corazón de tamaño normal. Sin derrame pericárdico. Esqueleto torácico sin lesiones destructivas ni traumáticas. Pequeñas calcificaciones mamarias izquierdas.
IMPRESIÓN: Nódulos pulmonares derechos, estables en tamaño. Bronquiectasias bibasales. Leve dilatación del tronco de la arteria pulmonar.